TC DE TÓRAX
HALLAZGOS: Se obtiene contraste adecuado de la arteria pulmonar y sus ramas. Imagen de trombo ocluyendo parcialmente la rama izquierda, con extensión hacia ramas segmentarias del LS y lóbulo inferior de ese lado, sin cambios significativos. Tronco de la arteria pulmonar dilatado (43 mm). Leve dilatación del VD, con relación VD/VI mayor a 1. Drenajes pleurales izquierdos. Se ha drenado el derrame pleural loculado, persistiendo solo una lámina de líquido y pequeño neumotórax residual. Reexpansión del LII, con pequeño foco de condensación en segmentos basales. Sonda transesofágica avanzada al estoma línea venosa yugular derecha con su diámetro en vena cava superior.